Tomografía computada de tórax
Hallazgos: Tubo orotraqueal a 3,2 cm de la carina, permeable. Pulmones adecuadamente insuflados. Escasa cantidad de derrame pleural bilateral, laminar, asociado a condensaciones atelectásicas posteriores, especialmente a izquierda. Grandes vasos mediastínicos de calibre normal, permeables. Linfonodos mediastínicos e hiliares de tamaño normal. Corazón de tamaño conservado. No se observa derrame pericárdico. Esqueleto torácico sin rasgos de fractura aguda evidentes. Calcificaciones de aspecto secuelar en plano costocondral superior y periclavicular bilateral.
Impresión: Leve cantidad de derrame pleural asociado a condensaciones atelectásicas.